DESCRIPCIÓN DE HALLAZGOS:
Vía aérea central permeable. Ocupación por material mucoso de bronquios segmentarios basales de ambos lóbulos inferiores. Atelectasia del segmento lateral del lóbulo medio y basal izquierda. Foco de condensación - Atelectasia basal derecho. En el segmento superior del lóbulo inferior derecho a una zona hipodensa tumefacta, con cavitación central, con aspecto de laceración pulmonar. Leve neumotórax derecho. Moderado derrame pleural derecho, parcialmente loculado, identificando en su aspecto declive áreas de mayor densidad, de aspecto hemático. Derrame pleural laminar izquierdo. Tubo de drenaje ingresando por la pared costal derecha, con extremo distal en el segmento superior del lóbulo inferior derecho, sin relación con el derrame. Enfisema de las partes blandas costales derechas adyacentes. Grandes vasos mediastínicos de calibre y trayecto conservados. Ateromatosis calcificada del arco aórtico y vasos supraaórticos. Leve aumento de tamaño de la aurícula derecha. Restantes cámaras cardíacas de tamaño conservados. No se identifica derrame pericárdico. No se observan adenopatías. Fractura antigua del cuarto arco costal anterior derecho. Nódulos tiroideos izquierdo de hasta 13 mm.

IMPRESIÓN:
Leve neumotórax derecho asociado a moderado derrame pleural parcialmente loculado, con áreas de aspecto hemático. Tubo de pleurostomía derecho con su extremo en espesor de parénquima pulmonar, no en relación al derrame. Área de laceración pulmonar en lóbulo inferior derecho. Foco de condensación - Atelectasia basal derecho. Múltiples focos de impactación mucosa bronquial en lóbulos inferiores. Atelectasia segmentaria basal izquierda y derrame pleural laminar. Nódulos tiroideos izquierdos.